TC DE TÓRAX
HALLAZGOS: Árbol tráqueo-bronquial principal permeable. El tronco de la arteria pulmonar se encuentra en rango límite, mide 30 mm. Resto de grandes vasos de calibre normal. Ateromatosis cálcica en arco aórtico y arterias coronaria. Pulmones bien insuflados, no se observan focos de condensación. Pequeño nódulo calcificado de 2mm ubicado en segmento lateral del lóbulo medio. No se observa derrame pleural ni neumotórax. Linfonodos mediastínicos de tamaño normal. Corazón de tamaño normal. Incidentalmente a nivel del abdomen se observan signos de nefropatía crónica bilateral asociado a presencia de cálculo de 4,4 mm en el riñón derecho.
IMPRESIÓN: Ateromatosis calcica de la aorta y de arterias coronarias. Signos de nefropatía crónica bilateral asociado a nefrolitiasis derecha.